TC de tórax
Hallazgos: Adecuada opacificación de la arteria pulmonar y sus ramas principales. No se observa defectos de llene sugerentes de trombos. Corazón de tamaño normal, con adecuada relación VD/VI. Calcificación en el plano valvular mitral y en coronarias. Pericardio fino. Tronco de la arteria pulmonar dilatado, mide 38 mm, sin cambios. Placas ateromatosas calcificadas en aorta y vasos supraaórticos. Tráquea y bronquios principales permeables. Tubo traqueal a 34 mm de la carina. Similar extensión del compromiso pulmonar, con mayor densidad de las condensaciones periféricas en lóbulos inferiores, mayor a izquierda y del LSD, las que determinan significativa disminución de volumen y distorsión de la arquitectura. No se observa derrame pleural ni neumotórax. Pequeña adenopatía hiliar derecha, de similar tamaño. Sonda enteral con extremo distal en cuerpo gástrico. Catéter venoso de inserción periférica izquierdo con extremo distal en vena innominada. No han aparecido lesiones óseas agresivas. Fractura de la plataforma inferior de vértebra lumbar alta, estable.
Impresión: Sin evidencia de tromboembolismo pulmonar. Similar extensión del compromiso pulmonar, con mayor disminución de volumen y distorsión de la arquitectura en lóbulos inferior izquierdo y superior derecho. Resto del estudio sin cambios significativos.